INFORME DE TC DE TÓRAX
HALLAZGOS: Tráquea permeable. En la región central del lóbulo superior derecho, se identifica una masa lobulada que mide aproximadamente 55 x 41 x 56 mm en sus ejes principales, con un nódulo satélite de 4 mm adyacente a su aspecto posterior. Dicha masa se extiende al hilio pulmonar, alcanzando el nivel de la carina, engloba el bronquio lobar y sus ramas segmentarias, las que se encuentran disminuidas de calibre, así como la rama para el lóbulo superior de la arteria pulmonar derecha, especialmente la del segmento apical. Pequeño nódulo menor a 2 mm en el segmento basal lateral del lóbulo inferior derecho (imagen 163). Leve engrosamiento septal del lóbulo superior derecho. Atelectasias subsegmentarias basales izquierdas. No se identifica derrame pleural ni neumotórax. Corazón de tamaño normal. No se identifica derrame pericárdico. Linfonodo paratraqueal inferior izquierdo de 12 mm. Lesión osteolítica con pequeño componente de partes blandas de la apófisis transversa de T3.
IMPRESIÓN: Masa pulmonar central del lóbulo superior derecho de aspecto neoplásico, con las características descritas. Adenopatía paratraqueal inferior izquierda. Lesión osteolítica de apófisis transversa de T3, de aspecto secundario. Pequeño nódulo pulmonar del lóbulo inferior derecho, de naturaleza indeterminada.